TOMOGRAFÍA COMPUTADA DE TÓRAX

HALLAZGOS:
Árbol traqueo-bronquial principal permeable. No se identifican focos de condensación ni nódulos de aspecto sospechoso. Bandas atelectásicas subsegmentarias bibasales Tronco la arteria pulmonar de calibre aumentado, que mide 31 mm. Ateromatosis calcificada aórtica y de troncos supraaórticos. El resto de los grandes vasos mediastínicos de trayecto y calibre normales. No se observa derrame pleural ni pericárdico. Corazón de tamaño normal. No se identifican adenopatías mediastínicas. No significa lesiones óseas torácicas destructivas

IMPRESIÓN:
Dilatación del tronco arteria pulmonar que podría corresponder a signos de hipertensión pulmonar. Ateromatosis calcificada aórtica y de troncos supraaórticos